Informe de TC de tórax
Descripción de hallazgos: Árbol tráqueo-bronquial principal permeable. Gruesas bandas atelectasicas en ambos lóbulos inferiores. Finas opacidades lineales subpleurales en lobulos inferiores, ya visibles en estudio anterior. Pequeños nódulos pulmonares calcificados bilaterales, menores a 3 mm, de aspecto benigno. Nódulo pulmonar periférico de 7 mm en el segmento superior del LII, ya visible en examen previo. Nódulos de 2 mm en el segmento superior del LID, sin cambios. Nódulo de 4 mm en el segmento apicoposterior del LSI. No se observa derrame pleural. Alambres de esternotomía media continuos y bien alineados. Corazón de tamaño normal. Relación VD/VI menor a 1. Válvula mitral protésica. Grandes vasos mediastínicos de trayecto y calibre normal, permeables. El tronco de la arteria pulmonar mide 28 mm, la aorta ascendente mide 30 mm y la descendente 25 mm, de calibre normal. No se observa linfonodos mediastínicos aumentados de tamaño. Aorta elongada, con placas ateromatosas parietales. Aplastamiento vertebrales dorsales múltiples sin masa de partes blandas ni compromiso del canal raquideo. Estas fracturas no estaban presentes en examen anterior
Impresión: Nódulos pulmonares sin cambios al comparar con examen previo del 2010. Bandas atelectásicas bilaterales. Aterosclerosis aórtica Aplastamientos vertebrales multiples.